Informe de TC de tórax

Descripción de hallazgos:
Árbol traqueo-bronquial principal permeable. Sin imágenes de condensación ni nódulos sospechosos. Superficies pleurales y pericardio sin alteraciones. Corazón de tamaño normal. Grandes vasos mediastínicos de trayecto y calibre normales. Se observan escasas calcificaciones parietales en arco aórtico y aorta descendente No se observan linfonodos mediastínicos aumentados de tamaño. Esqueleto torácico con cambios degenerativos. No se observan lesiones líticas ni traumáticas. Pequeña hernia diafragmática posterior con contenido adiposo. Lesión de estirpe lipomatoso en el músculo trapecio derecho.

Impresión:
Examen sin evidencia de invasión intra-torácica Ateromatosis aórtica